Hallazgos: Árbol tráqueo bronquial principal permeable. Cambios post quirúrgicos en el pulmón derecho caracterizado por algunas bandas parenquimatosas densas sin cambios. Nódulo sólido basal posterior del lóbulo inferior derecho, adyacente al plano de sutura, ha disminuido de tamaño, mide 11 mm (previamente 15 mm. Imagen 152) y se ha cavitado. Nódulo sólido en el segmento ápico posterior del lóbulo superior izquierdo de 3 mm (Imagen 118, sin cambios). Nódulo calcificado en el segmento lateral del lóbulo inferior izquierdo de 3 mm (Imagen 174, sin cambios). No se identifican nuevos nódulos. Superficies pleurales y pericardio sin alteraciones. Corazón de tamaño normal. No se identifica linfonodos mediastínicos aumentados de tamaño. Fractura antigua del VII arco costal posterior derecho. No se identifican lesiones óseas infiltrativas. Reservorio de quimioterapia pectoral derecho, con catéter con extremo distal en vena cava superior.
Impresión: Nódulo pulmonar basal derecho de menor tamaño respecto a estudio previo. Resto del estudio sin cambios.